TC DE TÓRAX
DESCRIPCIÓN DE HALLAZGOS: Pequeño nódulo pulmonar del lóbulo superior izquierdo de 3 mm de diámetro sin cambios. Adenopatía mediastínica pre vascular sin cambios. No han aparecido nuevos pulmonares. No se observa derrame pleural. Árbol tráqueo bronquial principal permeable. Estructuras vasculares mediastínicas sin alteraciones. Catéter de quimioterapia con su extremo distal en vena cava superior. Cámaras cardiacas de tamaño normal. CONLCUSION: Examen sin evidencias de progresión de su enfermedad.